Descripción de hallazgos:
Foco de condensación en lóbulo medio e inferior derecho. Moderado derrame pleural derecho. En el pulmón izquierdo se observa atelectasia cicatricial del segmento anterior del lóbulo superior asociado a bronquiectasias y disminución de volumen del lóbulo inferior con bronquiectasias cilíndricas y quísticas ya visibles en el estudio anterior. No se observa derrame pleural izquierdo. No se observa nódulos pulmonares. Arbol traqueo bronquial principal permeable. Grandes vasos de configuración y calibre conservado. Corazón de tamaño normal. Linfonodos hiliares derechos y mediastínicos aumentados de tamaño de hasta 1,2 cm., más probablemente reactivos.

Impresión:
Foco de condensación del lóbulo medio e inferior derecho. Moderado derrame pleural derecho. Adenopatías mediastínicas e hiliares derechas más probablemente reactivas.